Hallazgos:
Parénquimas pulmonares de volumen y arquitecturas normales. Corazón y estructuras vasculares del mediastino de calibre y trayecto conservados. Pulmones de volumen normal, sin compromiso difuso ni áreas de consolidación. Pequeños nódulos de 3 a 4 mm en ambos lóbulos inferiores de aspecto indeterminado. Nódulo en vidrio esmerilado puro de 4 mm en el lóbulo superior derecho. No hay derrame pleural ni pericárdico. Tráquea y vía aérea central permeable. Finos tractos parenquimatosos en los lóbulos superiores de aspecto residual.

Impresión:
Pequeños nódulos pulmonares de aspecto indeterminado. Nódulo subsólido lóbulo superior derecho.